Tomografía computada de tórax
Antecedente clínico: Vasculitis. Tráquea y bronquios principales permeables. Estructuras vasculares mediastínicas de trayecto y calibre normales. Corazón de tamaño normal. Pericardio fino. No se observan nódulos ni focos de condensación pulmonar. No se observa derrame pleural. No se observa linfonodos mediastínicos aumentados de tamaño.
Impresión: Examen sin hallazgos patológicos significativos.